TOMOGRAFÍA COMPUTADA DE TÓRAX
HALLAZGOS: Vía aérea principal permeable, con engrosamiento bronquial difuso. Disminución de volumen de la língula, asociado a bronquiectasias cilíndricas, predominantemente en el segmento inferior, sin cambios. Persistencia de los nódulos centrolobulillares bilaterales con morfología de "árbol en brote", de predominio en los lóbulos inferiores. En el LII se asocia a un pequeño foco de condensación lobulillar que ha aumentado de tamaño. Mínimo enfisema centrolobulillar y paraseptal. No se identifican nódulos de carácter sospechoso. Superficies pleurales y pericardio sin alteraciones. Corazón de tamaño normal. Grandes vasos mediastínicos de trayecto y calibre normales, con ateromatosis calcificada aórtica y de vasos supraaórticos. No se identifican adenopatías mediastínicas. Algunos linfonodos mediastínicos e hiliares derechos calcificados, sin cambios. No se identifican lesiones óseas de aspecto infiltrativo. Secuelas de fracturas de arco costales anteriores derechos. Pequeña hernia hiatal por deslizamiento. Nódulo hipodenso tiroideo izquierdo. Pequeños lesiones quísticas hepáticas, sin variaciones.
IMPRESIÓN: Signos de bronquiolitis infecciosa bilateral, con similar extensión.